Hallazgos: Arbol traqueobronqueal permeable. No se identifican focos de condensación ni nódulos pulmonares sospechosos. Nódulo puntiforme calcificado en segmento anterior del lóbulo superior derecho, benigno. Corazón de tamaño normal. Calcificaciones en vasos coronarios. Superficies pleurales y pericardio sin alteraciones. Grandes vasos mediastínicos de calibre conservado. Ateromatosis parcialmente calcificada del arco aórtico. Vena cava superior izquierda persistente de pequeño calibre, que drena al seno coronario sin dilatación significativa. Cuatro venas pulmonares que confluyen normalmente en la aurícula izquierda y la vena cava inferior a derecha drena normalmente a la aurícula derecha. Linfonodos mediastínicos tamaño normal. Esqueleto torácico sin lesiones traumáticas evidentes. En el 8º arco costal posterior derecho se aprecian dos pequeñas lesiones hipodensas, de bordes escleróticos definidos y con áreas centrales de densidad adiposa. Cambios post quirúrgicos en la unión esofagogástrica.
Impresión diagnóstica: Ateromatosis aórtica y coronaria. Dos pequeñas lesiones óseas hipodensas en el octavo arco costal posterior derecho, de aspecto no agresivo.